TC de tórax

Descripción de hallazgos:
Vía aérea central permeable. No se observa focos de condensación, derrame pleural ni neumotórax. Persiste el retículo subpleural asociado a bronquielectasias por tracción de ambos lóbulos inferiores, sin variaciones significativas. Bandas fibrosas pleuroparenquimatosas en ambos ápices y lóbulos inferiores. Enfisema paraseptal leve y trazas de enfisema centroacinar. Corazón de tamaño normal. Pericardio fino. Grandes vasos mediastínicos de trayecto y calibre normales. Ateromatosis aórtica y de vasos supraaórticos sin variaciones. No se identifican adenopatías mediastínicas. Anastomosis esófago enteral término lateral permeable. Nódulos tiroideos, sin cambios. No han aparecido lesiones óseas traumáticas ni destructivas en el esqueleto torácico.

Impresión:
Enfisema paraseptal leve y trazas de enfisema centroacinar. Enfermedad pulmonar intersticial con componente fibrótico con patrón indeterminado, sin variación significativa. Ateromatosis aórtica y de vasos supraaórticos. Nódulos tiroideos.